TOMOGRAFÍA COMPUTADA DE TÓRAX

HALLAZGOS:
Pulmones de volumen conservado. En ambos pulmones se observa escasas imágenes reticulares intralobulillares de distribución preferentemente periférica de aspecto intersticial. No se observa paralización. El árbol tráqueo-bronquial se observa permeable. Se observa discreto aumento de grosor de las paredes bronquiales en prácticamente todos los lóbulos con dilatación cilíndrica varicosa de ellos, también en todos los lóbulos. En la língula se aprecia además algunas densidades centro-lobulillares periféricas que impresionan corresponder a impactación mucosa en la vía aérea pequeña. Algunos nódulos pulmonares calcificados bilaterales de aspecto residual. No se observa linfonodos mediastínicos aumentados de tamaño. Placas calcificadas en las paredes aórticas. Tronco de la arteria pulmonar de calibre dentro de rangos normales. Cámaras cardíacas de tamaño normal. Pequeñas hernias diafragmáticas posteriores con contenido adiposo. En ambos hemitórax se observa algunas zonas de discreto engrosamiento pleural.

IMPRESIÓN:
Enfermedad pulmonar intersticial y de la vía aérea.